TC de tórax
Hallazgos: Árbol tráqueo-bronquial principal permeable. No se identifican imágenes de condensación. Pequeño nódulo en el segmento lateral del lóbulo medio sin cambios. No se observan otros nódulos mayores de 4 mm. Disminución del derrame pleural bilateral actualmente laminar a derecha y leve a izquierda. Se identifican bandas atelectásicas lineales bibasales. Moderado derrame pericárdico que ha aumentado respecto a estudio previo. Corazón de tamaño aumentado a expensas de cavidades derechas sin cambios respecto a estudio previo. Arteria subclavia derecha aberrante conocida. Resto de grandes vasos del mediastino de trayecto conservado y permeables. Circulación colateral de pared torácica izquierda . Reservorio subcutáneo en pared torácica superior derecha sin cambios , con son catéter con su extremo distal en tronco venoso braquiocefálico derecho. No se observan linfonodos mediastínicos aumentados de tamaño. Resto sin cambios.
Impresión diagnóstica: Derrame pleural bilateral de menor cuantía que en estudio previo. Moderado derrame pericárdico de mayor cuantía que en estudio previo. Resto del estudio sin cambios.